TC de tórax

Hallazgos:
Árbol tráqueo bronquial principal permeable. Opacidad nodular en situación paravertebral del segmento basal posterior del lóbulo inferior derecho y que contacta la superficie pleural, que se observa menor volumen que estudio anterior y sin cambios significativos de tamaño en los controles más antiguos hasta el año 2015. No han aparecido otros nódulos pulmonares. Escasas opacidades lineales irregulares y periféricas en el aspecto anterior del lóbulo superior izquierdo sin cambios, posiblemente post actínicas. Banda atelectásica basal izquierda, sin cambios. Pericardio sin alteraciones. No se identifica derrame pleural. Grandes vasos de trayecto y calibre normal. Placas calcificadas en arco aórtico. Corazón de tamaño normal. No se observan adenopatías hiliares ni mediastínicas. Esqueleto torácico sin lesiones óseas traumáticas ni destructivas evidentes. Cambios degenerativos en columna dorsal. Pequeña hernia hiatal por deslizamiento. Catéter venoso con extremo distal en tronco braquicefálico izquierdo.

Impresión:
Opacidad nodular del lóbulo inferior derecho estable en los controles. Cambios post actínicos periféricos del lóbulo superior izquierdo, sin variaciones significativas. Ateromatosis aórtica.